TOMOGRAFÍA COMPUTADA DE TÓRAX

HALLAZGOS:
Árbol traqueo-bronquial principal permeable. Disminución de volumen pulmonar bilateral, en relación con compromiso difuso fibrosante tanto peribroncovascular como periférico, mayor a izquierda, caracterizado por áreas de panal, bronquiectasias y bronquiolectasias por tracción, algunos quistes y vidrio esmerilado, de distribución heterogénea. No se observa focos de condensación ni se reconoce nódulos sospechosos. No se observa derrame pleural ni neumotórax. Neumomediastiano leve y leve enfisema de partes blandas cervical inferior. No se observa imágenes categóricas de lesión de vía aérea principal ni del tubo digestivo. No se observa colecciones mediastínicas. Grandes vasos de trayecto conservado. Tronco la arteria pulmonar de 31 mm. Calcificaciones parietales aórticas, de troncos supraaórticos y de vasos coronarios. Corazón de tamaño normal. Prótesis valvular mitral. No se observa derrame pericárdico. Pequeña hernia hiatal por deslizamiento. No se observa linfonodos mediastínicos mayores a 10 mm. Linfonodo paratraqueal inferior y lobar izquierdo calcificados. Esqueleto torácico sin lesiones de aspecto agresivo. Cambios degenerativos en columna dorsal, con leve acuñamiento de la plataforma superior de T9.

IMPRESIÓN DIAGNÓSTICA:
Enfermedad pulmonar difusa fibrosante avanzada. Neumomediastino leve. Ateromatosis aortocoronaria y de vasos supraaórticos.